HALLAZGOS: Adecuado contraste de arteria pulmonar y ramas principales. Defectos de llene periféricos en arterias interlobares y defectos de llenes centrales en ramas subsegmentarias ramas segmentarias basal anterior del lóbulo inferior derecho, segmento lingular inferior y basal lateral del lóbulo inferior izquierdo, compatibles con trombos. El tronco de la arteria pulmonar mide 28 mm. El corazón de tamaño conservado, con una relación VD-VI menor de 1. Aorta de calibre normal, con placas de ateroma mixtas parietales. Linfonodos prevasculares, paratraqueales superiores e inferiores derechos y subcarinales de hasta 10 mm. Vía aérea principal permeable. Atelectasia y opacidades en vidrio esmerilado en el lóbulo inferior derecho. Múltiples nódulos pulmonares sólidos de distribución al azar, los mayores de aproximadamente 7 mm. Engrosamiento del intersticio axial y periférico bilateral, algo mayor a derecha. Leve derrame pleural derecho. Lesión lítica con componente de partes blandas que compromete el tercer arco costal anterior derecho.
IMPRESIÓN: Hallazgos compatibles con tromboembolismo pulmonar bilateral, sin signos de sobrecarga ventricular derecha. Atelectasia y opacidades en vidrio esmerilado en el lóbulo inferior derecho, que pudieran corresponder a áreas de infarto - hemorragia. Leve derrame pleural derecho. Nódulos pulmonares bilaterales y lesión lítica costal derecha compatibles con implantes secundarios. Algunos signos de edema intersticial pulmonar bilateral. Ateromatosis cálcica aórtica.